TC de tórax
Hallazgos: Examen técnicamente adecuado, con buena opacificación de la arteria pulmonar y sus ramas. Defecto de llenado central en la rama para el segmento anterior del LSD. Tronco de la arteria pulmonar mide 24 mm. Aorta torácica de calibre normal. Cámaras cardíacas de tamaño conservado, con adecuada relación ventricular. Leve derrame pericárdico. Adenopatías de mayor tamaño y número; paratraqueales derechas de hasta 13 mm, subcarinales de 20 mm e hiliares derechas de hasta 10 mm. Vía aérea principal permeable. Significativo aumento de tamaño y número de las metástasis pulmonares, las de mayor tamaño de centro hipodenso. A izquierdo conforman grandes masas necróticas que abarcan gran parte del hemicampo, desplazando el mediastino a contralateral, incluyendo corazón y vasos hiliares. La de mayor tamaño compromete LSI y LII, mide 140 x 96 x 150 mm en los ejes transverso, anteroposterio y cefalocaudal, otra lingular de 91 x 89 mm infiltra el pericardio y desplaza el VI a derecha, y otra del LII mide 98 x 75 mm, todas son de aspecto necrótico con realce heterogéneo y se asocian a engrosamiento nodular y leve cantidad de líquido pleural y pericárdico. Presentan focos hiperdensos que no varían de tamaño ni morfología entre la serie 1 y 2. A derecha destaca basal lateral del LID que infiltra pleura parietal y el espacio extrapleural y otra perihiliar de mayor tamaño que mide 74 x 66 mm y contacta la pleura diafragmática. No se observa lesiones óseas de aspecto agresivo.
Impresión: Tromboembolismo pulmonar segmentario superior derecho, de aspecto agudo y sin signos de sobrecarga derecha. Significativa progresión de tamaño y número de las metástasis pulmonares. A izquierda conforman grandes masas necróticas que ocupan gran parte del hemicampo desplazando el mediastino a contralateral. Infitran pleura parietal, mediastínica y pericardio, y se asocian a leve derrame pleural y pericárdico. Progresión de tamaño y número de las adenopatías mediastínicas e hiliares.